TC DE TÓRAX
HALLAZGOS: Árbol tráqueo-bronquial principal permeable. Cambios postquirúrgicos en el segmento apical del lóbulo superior derecho. Sin imágenes de condensación ni nódulos. No se observa derrame pleural. Grandes vasos mediastínicos de trayecto y calibre normales. Calcificaciones parietales aórticas. Corazón de tamaño normal, con calcificaciones de las arterias coronarias. Sin derrame pericárdico. No se observa linfonodos mediastínicos aumentados de tamaño.
IMPRESIÓN DIAGNÓSTICA: Cambios postquirúrgicos post resección de nódulos del segmento apical del LSD. Calcificaciones de las coronarias. Ateromatosis aórtica.